TC de tórax
Hallazgos: Árbol traqueo bronquial principal permeable. Opacidades de relleno alveolar mal definidas en los segmentos basales posterior y lateral del lóbulo inferior derecho. Atelectasias subsegmentarias en el segmento lateral del lóbulo medio. Adyacente a ésta se observa un nódulo sólido de 5 mm (imagen 259). Nódulo sólido bien delimitado de 9 mm en el segmento basal anterior del lóbulo inferior derecho (imagen 286). Nódulo poligonal de 6 mm adyacente a la cisura mayor izquierda, posiblemente linfonodo intrapulmonar. Mínimo enfisema pulmonar en lóbulos superiores. Superficies pleurales y pericardio sin alteraciones. Corazón de tamaño normal. Calcificaciones coronarias y valvular aórtica. Grandes vasos mediastínicos de calibre y trayecto normales, permeables. Ateromatosis cálcica aórtica. Linfonodos mediastínicos de tamaño normal. Hernias de Bochdalek bilaterales con contenido adiposo, de mayor tamaño a izquierda. Esqueleto torácico sin lesiones traumáticas ni infiltrativas evidentes. Hernia hiatal por deslizamiento. Pequeña imagen focal hipodensa hepática en el segmento IV a, que puede corresponder a quiste. Quiste renal derecho de 82 mm.
Impresión: Opacidades de relleno alveolar en lóbulo inferior derecho, que pueden estar en el contexto de patología inflamatoria - infecciosa. Nódulos pulmonares derechos de naturaleza indeterminada. Mínimo enfisema pulmonar. Ateromatosis aorto-coronaria. Hernia hiatal.